Informe de TC de tórax

Hallazgos:
Árbol traqueo-bronquial principal permeable. Ha aparecido zona focal de vidrio esmerilado en el segmento lingular superior. Las densidades centrolobulillar antes descritas en el lóbulo superior izquierdo han desparecido. No hay cambios en los pequeños nódulos pulmonares sólidos de hasta 4 mm. No han aparecido nuevos nódulos pulmonares. Superficies pleurales sin alteraciones. Corazón de tamaño normal. Leve derrame pericárdico sin cambios. Se mantienen de similar tamaño las adenopatías subcarinales, retrotraqueal, paraaórticas, prevasculares paracardicas. Aumento de tamaño de la adenopatía axilar derecha de 25 mm (previo 22 mm). Grandes vasos mediastínicos de trayecto y calibre normales. Esqueleto torácico sin lesiones destructivas ni infiltrativas evidentes. Cambios degenerativos en la columna dorsal. Reservorio de quimioterapia región pectoral izquierdo con catéter con extremo distal insinuado en vena cava superior, sin cambios. Tiroides aumentada de tamaño, con un pequeño nódulo hipodenso derecho, sin cambios.

Impresión:
Vidrio esmerilado focal en la língula, que podría ser de origen inflamatorio. Aumento de tamaño de la adenopatía axilar derecha, resto de las adenopatías sin cambios. Resto sin cambios.